Hallazgos: Examen técnicamente adecuado, con buena opacificación de la arteria pulmonar y sus ramas. No se observan defectos de llene en el árbol arterial pulmonar compatibles con trombos. Tronco de la arteria pulmonar de 31 mm de diámetro. Cardiomegalia, con relación VD/VI < 1. No se observa derrame pericárdico. Tenues calcificaciones coronarias. Grandes vasos mediastínicos de trayecto y calibre normales, placas ateromatosas calcificadas en el arco aórtico y vasos supraaórticos. No se observan linfonodos mediastínicos aumentados de tamaño. No se observa derrame pleural ni neumotórax. Árbol traqueo-bronquial principal permeable. Pulmones sin imágenes de condensación. Nódulo pulmonar espiculado en el segmento anterior del LSD, mide 11 mm (imagen 99). Algunas opacidades centrolobulillares y con morfología de “árbol en brote” en el lóbulo medio, língula y ambas bases pulmonares, con tenues áreas de vidrio esmerilado en la base derecha. Moderado enfisema pulmonar paraseptal y centrolobulillar bilateral, de predominio en lóbulos superiores. Esqueleto torácico sin lesiones óseas traumáticas ni destructivas.
Impresión diagnóstica: Examen sin evidencias de tromboembolismo pulmonar. Signos de bronquiolitis, que puede estar en contexto inflamatorio-infeccioso. Nódulo pulmonar derecho, de aspecto sospechoso. Moderado enfisema pulmonar bilateral. Cardiomegalia. Signos de hipertensión pulmonar. Ateromatosis aórtica y coronaria.